Informe de TC de tórax

Descripción de hallazgos:
Masa neoplásica conocida centrada en el lóbulo superior derecho que ha aumentado significativamente de tamaño, actualmente mide 123 x 93 x 83 en sus ejes transverso, anteroposterior y cefalocaudal respectivamente, con realce heterogéneo y áreas hipodensas. Se evidencia mayor extensión hacia la pared torácica superior derecha en su aspecto ocupando el espacio axilar, asociado a destrucción del primer, segundo y tercer arco costal ipsilateral; invasión mediastínica con similar compromiso circunferencial de la aorta ascendente e infiltración de la vena cava superior (con oclusión completa de esta), presencia de colaterales venosas a través de la pared torácica derecha hacia la vena cava inferior. Destaca el menor compromiso y estenosis de la arteria pulmonar derecha. No se evidencian cambios significativos respecto a las venas pulmonares ipsilaterales persistiendo un flujo filiforme en la vena pulmonar inferior derecha. Persiste el foco de condensación en el segmento posterior del lóbulo superior derecho y leve disminución de tamaño del foco de condensación del segmento medial del lóbulo medio. Aumento del derrame pleural moderado a derecha. No se observa derrame pleural izquierdo. Reservorio pectoral derecho de quimioterapia con extremo distal de catéter proyectado en el espacio subclavio izquierdo, pero sin clara relación con trayecto vascular, aparentemente se encuentra en situación extravascular. Resto sin cambio

Impresión diagnóstica:
Neoplasia pulmonar avanzada, que ha aumentado significativamente de tamaño, con mayor extensión hacia la pared torácica ipsilateral. Menor grado de estenosis extrínseca de la arteria pulmonar derecha. aumento del derrame pleural moderado a derecha. Disminución de tamaño del foco de condensación del lóbulo medio. Oclusión total de la vena cava superior con flujo colateral a través de la pared torácica derecha. Catéter del reservorio con extremo en situación aparentemente extra vascular. Resto del estudio sin variaciones significativas.